TC de tórax

Descripción de hallazgos:
Árbol traqueo-bronquial principal permeable. No se observan imágenes de condensación ni nódulos sospechosos. Dilatación bronquial asociado a bandas parenquimatosas lineales en el lóbulo superior izquierdo, de aspecto secuelar. Algunas bronquiectasias cilíndricas en el lóbulo medio. Superficies pleurales y pericardio sin alteraciones. Grandes vasos mediastínicos de trayecto y calibre normales. No se observa linfonodos mediastínicos aumentados de tamaño. Esqueleto torácico sin lesiones traumáticas ni destructivas. Pequeña hernia diafragmática posterior derecha, de contenido adiposo, sin signos de complicación.

Impresión:
Examen sin evidencia de diseminación intratorácica. Cambios cicatriciales en el lóbulo superior izquierdo Bronquiectasias aisladas en el lóbulo medio.